Hallazgos:
Tráquea y bronquios de calibre normal, permeables. No se han agregado lesiones nodulares pulmonares ni áreas de condensación. No hay evidencias de derrame pleural. Corazón de tamaño normal. Arteria pulmonar de calibre normal. Aorta de calibre y trayecto normales. Reservorio de quimioterapia con catéter con extremo distal en vena cava superior. Pequeña adenopatía paracardíaca derecha de 7 mm no visible en estudio previo. Adenopatía paratraqueal inferior derecha de 11 mm, estable. Linfonodos de hasta 4 mm en la cadena mamaria interna derecha, no evidentes en estudio previo. Hernia hiatal por deslizamiento, con fondo gástrico ascendido al tórax. No se han agregado lesiones óseas. Hemangioma en cuerpo vertebral de T8. Material de osteosíntesis en húmero derecho.

Impresión:
Pequeñas adenopatía paracardíaca y en cadena mamaria interna a derecha, no visibles en estudio previo. Resto del examen sin variación significativa.